DESCRIPCIÓN DE HALLAZGOS:
Tráquea y bronquios permeables, de calibre conservado. Parénquima pulmonar sin focos de condensación ni nódulos. Opacidades lineales irregulares subcorticales en ambos pulmones, con leve predominio inferior y posterior asociado a algunas bronquiolectasias por tracción, especialmente en las regiones posteriores. No se observan focos de panalización ni aumento de densidad en vidrio esmerilado. No se observan focos de atrapamiento aéreo. Grandes vasos de trayecto y calibre normal. Ateromatosis aórtica y de arterias coronarias. Corazón de tamaño normal. Nódulo de 2,6 cm por delante de la aorta ascendente en el mediastino de contornos bien definidos y homogéneos con densidad de 46 UH luego del uso de contraste endovenoso. Glándulas suprarrenales normales.

IMPRESIÓN:
Signos de enfermedad pulmonar intersticial sin características de UIP. Podría corresponder a una NSIP. Nódulo en el mediastino anterior que puede corresponder a una adenopatía o una lesión dependiente del timo (timoma).